Hallazgos:
Examen técnicamente adecuado, con buena opacificación de la arteria pulmonar y sus ramas. No se observa defectos de llene en el árbol arterial pulmonar compatibles con trombos. Tronco de la arteria pulmonar de 24 mm de diámetro. Corazón globalmente aumentado de tamaño, con relación VD/VI < 1. Ateromatosis aorto-coronaria. No se observa linfonodos mediastínicos aumentados de tamaño. Moderado derrame pleural bilateral. Pericardio sin alteraciones. Árbol traqueo-bronquial principal permeable. Secreciones en tráquea y bronquio intermedio. Sonda enteral acodada en tercio distal del esófago. Atelectasia casi completa de los lóbulos inferiores. Opacidades nodulares centrolobulillares periféricas en el segmento posterior del LSD, posiblemente inflamatorias. Esqueleto torácico sin lesiones traumáticas o destructivas. Aumento difuso de tamaño de la glándula tiroides.

Impresión:
Examen sin evidencias de tromboembolismo pulmonar. Moderado derrame pleural bilateral. Cardiomegalia. Ateromatosis aorto-coronaria. Sonda enteral acodada en tercio distal del esófago. Bocio.